TOMOGRAFÍA COMPUTADA DE TÓRAX
HALLAZGOS: Arbol traqueo bronquial principal permeable. En el parénquima pulmonar no se advierte áreas de condensación, ni masas pulmonares. Muy escasos nódulos de distribución centro lobulillar y morfología en árbol en brote en lóbulo superior derecho, probablemente por fenómenos de impactación mucosa o pequeño foco de bronquiolitis infecciosa. Fenómenos atelectásicos en ambas bases pulmonares, que se revierten casi completamente en adquisición en prono persistiendo algunas bandas lineales posiblemente correspondientes a lesiones cicatriciales. No observo derrame pleural. Aorta y arteria pulmonar mantienen calibre normal y son permeables. El corazón de tamaño normal. No observo alteraciones pericárdicas significativas. No observo adenopatías mediastínicas.
IMPRESIÓN: Pequeño foco de bronquiolitis v/s impactación mucosa del lóbulo superior derecho. Fenómenos atelectásicos bibasales parcialmente reversibles.